TC DE TÓRAX

HALLAZGOS:
Árbol traqueo y bronquios principales permeables. Foco de condensación - atelectasia casi completa del lóbulo medio. Atelectasias subsegmentarias ambos lóbulos inferiores. No se identifican nódulos mayores de 5 mm. Superficies pleurales y pericardio sin alteraciones. Corazón de tamaño normal. Grandes vasos mediastínicos de trayecto y calibre normales. Ateromatosis aorto-coronaria y de vasos supraaórticos. No se observan linfonodos mediastínicos aumentados de tamaño. Linfonodo calcificado paratraqueal derecho de 8 mm. Esqueleto torácico sin lesiones de aspecto agresivo.

IMPRESIÓN:
Foco de condensación - atelectasia del lóbulo medio, que puede tener un origen inflamatorio - Infeccioso. Hallazgo imagenológico no sugerente de neumonía COVID 19. Ateromatosis aortocoronaria y de vasos supraaórticos.